DESCRIPCIÓN DE HALLAZGOS:
Se identifican numerosos nódulos pulmonares, los mayores de hasta 5 mm. El árbol traquea bronquial principal se observa permeable. No se observa linfonodos mediastínicos aumentados de tamaño. Las estructuras vasculares mediastínicas no presentan alteraciones, salvo algunas placas calcificadas en las paredes aórticas. Cámara cardíaca de tamaño normal. Calcificaciones de arterias coronarias.

IMPRESIÓN:
Nódulos pulmonares bilaterales compatibles con metástasis. Ateromatosis cálcica aórtica y coronaria.